TC DE TÓRAX

HALLAZGOS:
Traquea y bronquios principales permeables. Nódulo sólido de 3 mm en el lóbulo medio (Imagen 70) y otro de 2 mm en el segmento superior del lóbulo inferior izquierdo (Im 42). Nódulo en la cisura menor a derecha de bordes poligonales de 3 mm, con aspecto de linfonodo intrapulmonar. Leve derrame pleural izquierdo y laminar derecho. Pequeña condensación atelectásica basal izquierda y bandas atelectásicas bibasales. No se observan linfonodos mediastínicos aumentados de tamaño. Corazón de tamaño normal. Pericardio sin lesiones. Grandes vasos mediastínicos de trayecto y calibre conservado. Esqueleto sin lesiones óseas destructivas.

IMPRESIÓN:
Pequeños nódulos pulmonares de naturaleza indeterminada. Leve derrame pleural izquierdo y laminar a derecha.